TOMOGRAFÍA COMPUTADA DE TÓRAX

ANTECEDENTES CLÍNICOS:
Neoplasia mamaria operada. Disnea en estudio. Obs linfangitis.

HALLAZGOS:
Tráquea y bronquios permeables. Leve engrosamiento bronquial del segmento posterior del lóbulo superior derecho. En este segmento además se visualizan dos granulomas calcificados y nodulos centrolobulillares. No se observan focos de condensación, signos de compromiso intersticial ni nódulos sospechosos. Mínimo reticulado periférico en el lóbulo superior izquierdo de aspecto secuelar. Superficies pleurales sin engrosamientos o derrame. Aorta torácica y arteria pulmonar de calibre conservado. Corazón de tamaño normal. No se observan adenopatías hiliares o mediastínicas. Disminución de altura del cuerpo vertebral de L1. Clips quirúrgicos en la mama izquierda.

IMPRESIÓN:
Examen sin hallazgos sugerentes de diseminación en el tórax. Pequeños nódulos centrolobulillares en el lóbulo superior derecho que corresponden a signos de bronquiolitis o impactación mucosa de la vía aérea distal.